Tomografía computada de tórax
Hallazgos: Examen técnicamente adecuado, con buena opacificación de la arteria pulmonar y sus ramas. No se observan defectos de llene en el árbol arterial pulmonar principal compatibles con trombos. Tronco de la arteria pulmonar de 23 mm de diámetro. Cámaras cardiacas de tamaño conservado, con relación VD/VI < 1. Aneurisma con trombosis parietal de la aorta torácica descendente con diámetro máximo de 65 mm, sin cambios significativos. Placas hipodensas parcialmente calcificadas aórticas y de vasos supraaórticos. Las adenopatías necróticas paratraqueales inferiores derechas y subcarinales, así como el conglomerado de adenopatías hiliares derechas muestran discreto mayor tamaño. Estas últimas adenopatías determinan amputación de la vena pulmonar superior derecha y estenosan la rama interlobar de la arteria pulmonar. Conglomerado adenopático de aspecto necrótico de la región cervical inferior y paratraqueal superior derecha, que engloba las arterias subclavia y braquiocefálica derechas, que desplaza la traquea cervicotorácica a la izquierda, sin cambios significativos. Árbol traqueo-bronquial principal permeable, secreciones ocupando parcialmente el lumen de tráquea distal y bronquios principales. Oclusión del bronquio lobar para el lóbulo medio, de aspecto neoplásico con atelectasia lobar secundaria. Múltiples nódulos pulmonares, el de mayor tamaño adyacente a la cisura mayor derecha de aproximadamente 23 mm. Aumento del foco de condensación periférico del segmento posterior del lóbulo superior derecho, agregando también nuevos focos de condensación engrosamiento septal en el lóbulo superior derecho y en lóbulo inferior izquierdo. Atelectasia parcial del segmento anterior del lóbulo superior derecho y del lóbulo medio, agregando en control actual atelectasias subsegmentarias de algunos segmentos basales bilaterales. Enfisema centrolobulillar moderado a severo de predominio en lóbulos superiores, sin cambios. Ha aumentado significativamente el derrame pleural a derecha, de moderada cuantía. Derrame pleural leve izquierda. Engrosamientos nodulares con captación de contraste en las superficies pleurales a ambos lados. Catéter tipo Pigtail de drenaje pleural bien posicionado. Sonda enteral avanzada al abdomen. Resto sin cambios significativos.
Impresión: Examen sin evidencias de tromboembolismo pulmonar. Ha aumentado los focos condensación, actualmente localizados en ambos lóbulos superiores y en lóbulo inferior izquierdo. Moderado derrame pleural derecho y leve derrame pleural izquierdo, engrosamientos nodulares sugerentes de compromiso pleural neoplásico. Numerosos nódulos pulmonares bilaterales, compatible con implantes secundarios. Adenopatías necróticas supraclaviculares, mediastínicas e hiliares derechas, de discreto mayor tamaño. Oclusión del bronquio lobar para lóbulo medio en relación a masa adenopatías hiliar. Aneurisma de la aorta descendente, sin cambios.